Tomografía computada de tórax

Descripción de hallazgos:
Tráquea y bronquios principales permeables. Existe un compromiso pulmonar difuso, de patrón micronodular en distribución peri linfática, asociado a mínimo engrosamiento de los septos, lo que es asimétrico con mayor compromiso del campo derecho. Derrame pleural bi basal. Aorta y arteria pulmonar de calibre normales. Ganglios aumentados de tamaño en ambas regiones hiliares. Corazón de tamaño aumentado o calcificaciones coronarias. Dilatación difusa del esófago torácico. Pequeñas imágenes escleróticas costales, que probablemente representan implantes óseos de primario conocido.

Impresión:
Los hallazgos descritos en el campo pulmonar derecho sugieren linfangitis carcinomatosa. Derrame pleural bilateral mayor a izquierda. Ateromatosis coronaria. Dilatación esofágica. Pequeñas lesiones líticas esqueleticas, probablemente implantes en el contexto de su enfermedad de base.